INFORME DE TC DE TÓRAX
ANTECEDENTES: Síndrome febril prolongado. Obs TBC versus síndrome linfoproliferativo.
DESCRIPCIÓN DE HALLAZGOS: Tráquea y bronquios permeables. No se observan focos de condensación ni nódulos sospechosos. Banda atelectásicas subsegmentarias posteriores bilaterales. No se observa derrame pleural. Arteria pulmonar de calibre conservado. Aorta torácica de trayecto y calibre normal. Corazón de tamaño normal No se observan adenopatías hiliares o mediastínicas. Linfonodos cervicales inferiores y axilares normales. Estructura ósea sin lesiones destructivas e infra o infiltrativas.
IMPRESIÓN DIAGNÓSTICA: Banda atelectásicas basales.